DESCRIPCIÓN DE HALLAZGOS: Árbol tráqueo bronquial principal permeable. Engrosamiento bronquial. Enfisema centrolobulillar de predominio en lóbulos superiores. No se observan imágenes de condensación. Han aparecido dos nódulos pulmonares sólido de 8 y 7 mm en lóbulo superior derecho (imagen 141) y en lóbulo medio (imagen 191) respectivamente. Persiste opacidad nodular en vidrio esmerilado de 8 mm en lóbulo medio (imagen 174), sin cambios significativo de tamaño. Estabilidad del pequeño nódulo pulmonar de 3 mm descrito examen previo en língula (imagen 188). Superficies pleurales y pericardio sin alteraciones. Corazón de tamaño normal. Calcificaciones en arterias coronarias. Aorta de calibre y trayecto normal, con calcificaciones parietales. Aumento de tamaño de una adenopatía paratraqueal inferior derecha de 12 mm. Linfonodo retrocrurales de hasta 8 mm, sin cambios significativos. Esqueleto torácico sin lesiones traumáticas ni infiltrativas evidentes.
IMPRESIÓN DIAGNÓSTICA: Han aparecido al menos dos nódulos pulmonares en lóbulo superior derecho y medio sospechosos de lesiones metastásicas. Adenopatías mediastínica que no estaba presente en estudio anterior. Opacidad nodular en vidrio esmerilado persistente sin cambios. Leve enfisema pulmonar. Ateromatosis aortocoronaria.